INFORME DE TC DE TÓRAX
HALLAZGOS: Árbol traqueo-bronquial principal permeable. Extensas opacidades parcheadas en vidrio esmerilado de distribución predominantemente periférica que compromete todos los lóbulos pulmonares, con focos condensantes asociados especialmente en lóbulos inferiores y superior derecho. Nódulo calcificado en segmento apical del LSD, benigno. Superficies pleurales y pericardio sin alteraciones. Corazón de tamaño normal. Grandes vasos mediastínicos de trayecto y calibre normales. Ateromatosis cálcica aórtica. Adenopatías paratraqueales inferiores bilaterales e hiliares derechas de hasta 13 mm de aspecto reactivo. Esqueleto torácico sin lesiones infiltrativas ni traumáticas. Disminución difusa de la densidad hepática, compatible con esteatosis.
IMPRESIÓN: Hallazgos pulmonares altamente sugerentes de neumonía por COVID-19. Ateromatosis aórtica. Esteatosis hepática difusa.